TC de tórax

Hallazgos:
Tráquea y bronquios principales permeables. Pequeño foco periférico de condensación de forma irregular basal posterior del lóbulo inferior derecho, sin halo periférico. Bandas parenquimatosas de aspecto atelectásico en ambos lóbulos inferiores. Mínimo derrame pleural bilateral. No observo adenopatías mediastínicas, aorta y arteria pulmonar de calibre normal. Catéter venoso central por vía yugular interna izquierda con extremo distal a nivel de vena cava superior. No hay evidencia de neumotórax.